Tomografía computada de tórax

Hallazgos:
Tráquea y bronquios principales permeables. Pulmones adecuadamente insuflados, sin nódulos ni áreas de condensación. En el mediastino hay adenopatías. La aorta y la arteria pulmonar son de calibre normal. Corazón de tamaño normal. No hay derrames pleural ni pericárdico. No se encontró lesiones óseas.

Impresión:
Sin evidencias de extensión torácica de su enfermedad de base, ni otros hallazgos patológicos.